Hallazgos:
Árbol traqueo-bronquial principal permeable. Persiste patrón reticular fino intralobulillar, de predominio subpleural, dorsal y con gradiente ápico-basal, sin variaciones significativas. Sin panalización. Bandas densas bibasales sin cambios respecto a examen previo. No se observa focos de condensación ni nódulos sospechosos. Superficies pleurales y pericardio sin alteraciones. Corazón de tamaño normal. Grandes vasos mediastínicos de trayecto normal. El tronco de la arteria pulmonar mide 27 mm, la aorta ascendente mide 37 mm. Aorta y vasos supraaórticos con calcificaciones en su pared. No se observan lesiones óseas destructivas. Tiroides heterogénea, con pequeña calcificación en el lóbulo derecho. Reservorio de quimioterapia en región pectoral izquierda, con su extremo distal en la vena cava superior.

Impresión:
Examen sin evidencias de diseminación torácica. Enfermedad pulmonar intersticial sin cambios respecto a examen previo. Ateromatosis aórtica y de vasos supraaórticos